Tomografía computada de tórax
Hallazgos: Árbol tráqueo-bronquial principal permeable, secreciones ocupando parcialmente el lumen de la traquea. Deformación de las estructuras laringeas y a nivel de cuerdas vocales, que se sugiere evaluar dirigidamente. Grandes vasos mediastínicos de trayecto y calibre normal, con placas calcicas parietales en arco aortico. Evaluación del parenquima limitada por artefacto de movimiento respiratorio. Leves condensaciones atelectasicas bi basales, mayor a derecha. No se observa derrame pleural. No se observa linfonodos mediastínicos aumentados de tamaño. Corazón de tamaño normal. Calcificaciones parietales extensas en arterias coronarias. Sonda enteral con extremo distal en fondo gástrico.